Informe de TC de tórax

Hallazgos:
Árbol traqueo-bronquial principal permeable. No se identifican imágenes de condensación. Tenues opacidades parenquimatosas paramediastínicas bilaterales en ambos lóbulos superiores, de aspecto post actínico. Nódulo pulmonar sólido de 6 mm en el segmento basal lateral del lóbulo inferior izquierdo (imagen 209). No identifico otros nódulos pulmonares mayores de 5 mm. Algunos granulomas calcificados. Grandes vasos mediastínicos de calibre y trayecto conservados. Placas ateromatosas hipodensas parcialmente calcificadas en aorta y algunos vasos supraaórticos. No se observa derrame pericárdico. Leve derrame pleural bilateral, algo mayor a izquierda. Corazón de tamaño normal. No identifico linfonodos mediastínicos ni hiliares mayores de 10 mm. Esqueleto torácico sin lesiones de aspecto infiltrativo evidentes. Engrosamiento parietal difuso del esófago torácico. Particularmente a nivel del cardias se asocia a la presencia de una masa -conglomerado de adenopatías de aspecto ulcerado. Catéter venoso yugular derecho, con extremo distal en aurícula derecha.

Impresión:
Cambios parenquimatosos post actínicos en ambos lóbulos superiores. Nódulo pulmonar izquierdo de naturaleza indeterminada. Leve derrame pleural bilateral. Ateromatosis aórtica y de vasos supraaórticos. Engrosamiento parietal difuso del esófago torácico de naturaleza indeterminada, imprescindible correlacionar con estudio dirigido.